HALLAZGOS: Tráquea y bronquios principales permeables, de calibre conservado. Atelectasias lineales en el segmento basal posterior y basal lateral del lóbulo inferior izquierdo. No se observan imágenes de condensación ni nódulos pulmonares. Persiste derrame pleural izquierdo de discreto menor tamaño que en examen previo, asociado a engrosamiento pleural y lóculos sin mayores cambios, el mayor de 51 x 38 mm paravertebral izquierdo. No se observa derrame pleural a derecha. Corazón de tamaño normal. Pericardio sin alteraciones. Grandes vasos mediastínicos de calibre y trayecto conservados. La aorta ascendente mide 21 mm, la descendente 18 mm respectivamente. El tronco de la arteria pulmonar mide 21 mm. No se observa linfonodos mediastínicos aumentados de tamaño. Esqueleto torácico sin alteraciones.
IMPRESIÓN DIAGNÓSTICA: Derrame pleural izquierdo loculado de discreto menor tamaño que en examen previo. Atelectasias lineales basales izquierdas.